TC DE TÓRAX

DESCRIPCIÓN DE HALLAZGOS:
En el parénquima pulmonar persiste la involución quística de la metástasis pulmonares de igual numero, morfolgia y tamaño al comparar con estudio previo. No se observa aparición de nódulos pulmonares. Árbol tráqueo-bronquial principal permeable. Grandes vasos mediastínicos de trayecto y calibre normal. Pulmones bien insuflados, sin sombras de condensación. No se observa derrame pleural. No se observa linfonodos mediastínicos aumentados de tamaño. Corazón de tamaño normal.

IMPRESIÓN DIAGNÓSTICA:
Involución quística de las metástasis pulmonares sin cambios al comparar con examen previo.